Informe de TC de tórax
Hallazgos: Árbol traqueo-bronquial principal permeable. No se identifica focos de condensación. Pequeño nódulo periférico en vidrio esmerilado de 5 mm a nivel de língula (imagen 144, serie 2) inespecífico. No se observa nódulos de morfología sospechosa. Superficies pleurales y pericardio sin alteraciones. Corazón de tamaño normal. Grandes vasos mediastínicos de trayecto y calibre conservado. No se identifica linfonodos mediastínicos aumentados de tamaño. Esqueleto torácico sin lesiones óseas de aspecto agresivo.
Impresión: Sin evidencia de diseminación secundaria.